TC DE TÓRAX
HALLAZGOS: Árbol traqueo bronquial principal permeable. Leve engrosamiento parietal de bronquios segmentarios y subsegmentarios en ambos campos pulmonares. Nódulo sólido de 7 mm en el segmento anterior del LSI (imagen 142), de similares características en comparación con estudio previo. No se observan imágenes de condensación. Superficies pleurales y pericardio sin alteraciones. Aorta ascendente dilatada (42 mm) y trayecto normal. El resto de los vasos mediastínicos son de trayecto y calibre normales. Adenopatías paratraqueal derecha de 13 mm y subcarinal de 12 mm en su eje menor. Se observa también linfonodos hiliares aumentados de tamaño. Fractura en la plataforma superior de L1 e inferior de L2 sin cambios respecto a estudio previo.
IMPRESIÓN DIAGNÓSTICA: Nódulo pulmonar en el lóbulo superior izquierdo sin cambios significativos. Adenopatías mediastínicas e hiliares, también sin variaciones.